TC de tórax
Antecedentes clínicos: Tabaquismo crónico.
Descripción de hallazgos: Vía aérea permeable. Parénquima sin focos de condensación o nódulos mayores de 5 mm. Superficies pleurales normales. Aorta de trayecto y calibre normal. Arteria pulmonar de calibre conservado. Corazón de tamaño normal. Linfonodos hiliares y mediastínicos sin alteraciones. Esófago sin lesiones. Estructura ósea sin lesiones. Pequeños nódulos tiroideos.
Impresión: Examen sin hallazgos significativos.